Informe de TC de tórax
Descripción de hallazgos: Vía aérea central permeable. Escasas secreciones traqueales. Leve engrosamiento de las paredes bronquiales y bronquiolares. Enfisema centrolobulillar y paraseptal de predominio en ambos lóbulos inferiores, donde además se aprecian algunas bulas especialmente a derecha. Opacidad en vidrio esmerilado en la língula, LSI y en menor medida en ambos lóbulos inferiores. Atelectasia del LM. Pequeños focos de relleno alveolar en la língula y en LM. Opacidad nodular de 7 mm parcialmente delimitada en el segmento basal lateral del lóbulo derecho. Mínimo derrame pleural bilateral mayor a izquierda. No se observa neumotórax. Grandes vasos mediastínicos de trayecto y calibre conservados. Placas de ateroma calcificadas en el arco aórtico, coronarias y en vasos supraaórticos. Corazón de tamaño normal. Calcificaciones en relación a la válvula aórtica. No se observan adenopatías mediastínicas. Superficie pericárdica sin alteraciones. Esqueleto óseo sin lesiones destructivas. Cambios degenerativos de la columna dorsolumbar. S ecuelas traumáticas en el arco anterior de costillas derechas. Pequeños cálculos calcificados a nivel del bacinete vesicular. Lesión renal derecha de aspecto quística, de hasta 22 mm.
Impresión diagnóstica: Opacidades en vidrio esmerilado y pequeños focos de relleno alveolar bilaterales, que pueden tener un origen inflamatorio infeccioso. Enfisema pulmonar buloso. Opacidad nodular basal derecha de aspecto indeterminado. Derrame pleural bilateral laminar. Colelitiasis.